Hallazgos: Árbol tráqueo-bronquial principal permeable. Opacidades reticulares intralobulillares y septales irregulares, de distribución periférica, asociadas a bronquiectasias y bronquiolectasias por tracción. Areas de panalización en las regiones anteriores de ambos LS y en las posteriores de los lóbulos inferiores de mayor tamaño respecto a estudio previo. Escasas opacidades en vidrio esmerilado principalmente ubicadas en el LM y en ambos LI y algunas densidades centrolobulillares. Nódulo sólido de 4 mm de diámetro en el LSD sin cambios (imagen 79). No han aparecido nódulos pulmonares de aspecto sospechoso. No se observa derrame pleural ni pericárdico. Corazón de tamaño normal. Grandes vasos mediastínicos de trayecto normal. El tronco de la arteria pulmonar mide 30 mm. Ateromatosis cálcica de la aorta, del tronco braquiocefálico y de arterias coronarias. No se observan adenopatías hiliares ni mediastínicas. No se osbserva lesiones óseas traumáticas ni destructivas. Lesión focal hepática calcificada de 7 mm de diámetro sin cambios.
Impresión diagnóstica: Control de enfermedad pulmonar difusa con elementos de fibrosis que muestra leve progresión de estos últimos respecto al estudio previo. Por sus características cabe plantear la posibilidad de N. por hipersensibilidad crónica en el diagnostico diferencial. Ateromatosis cálcica aórtica, tronco braquiocefálico y de arterias coronarias.